Hallazgos: Árbol traqueo-bronquial principal permeable. Se observan secreciones con algunas burbujas en el lumen traqueal. Pulmón derecho disminuido de volumen con material de pleurodesis en su periferia, con atelectasias parciales pasivas del lóbulo inferior y medio. Atelectasias subsegmentarias basales izquierdas. Marcado engrosamiento pleural irregular a derecha con realce heterogéneo tras la administración de contraste, observándose derrame pleural tabicado de menor cuantía que en examen previo, con un lóculo apical y otro inferior con algunas burbujas aéreas en su interior. Leve a moderado derrame pleural izquierdo, de mayor cuantía que en examen previo. No hay evidentes engrosamiento de la pleura izquierda. Corazón de tamaño normal. Leve derrame pericárdico sin cambios. Grandes vasos mediastínicos de trayecto y calibre normales. Ateromatosis cálcica aortocoronaria y de ramas supraórticas. Reservorio de quimioterapia subcutáneo en hemitorax superior derecho, con catéter con extremo distal en vena cava superior. Adenopatías retrotraqueal de 14 mm, paratraqueales inferiores y paraesofágica de hasta 20 mm que impronta la pared posterior de la vena cava inferior adyacente, de mayor tamaño que en estudio previo. Esqueleto torácico sin lesiones agresivas. Fracturas antiguas costales inferiores derechas. Nódulos subcutáneos derechos de hasta 11 mm, que pueden corresponder a adenopatías, el mayor de ellos no presente en estudio previo.
Impresión diagnóstica: Control de mesotelioma. Derrame pleural bilateral con signos de loculación a derecha y cambios secundarios a pleurodesis, de menor cuantía a derecha. Derrame pleural izquierdo de mayor cuantía que en estudio previo. Adenopatías mediastínicas de mayor tamaño y cuantía que en estudio previo. Nódulos subcutáneos derechos que pueden corresponder a implantes secundarios.